TC DE TÓRAX

HALLAZGOS:
Árbol traqueo-bronquial principal permeable. No se observan imágenes de condensación. Nódulos subpleurales poligonales en LM y LID sin cambios. Nódulo sólido de 3mm en segmento lateral del LII, sin cambios con respecto a estudios previos. Superficies pleurales y pericardio sin alteraciones. Corazón de tamaño normal. Grandes vasos mediastínicos de trayecto y calibre normales. No se observan linfonodos mediastínicos aumentados de tamaño. Linfonodo retrocrural derecho de 6mm, sin cambios con respecto a exámenes anteriores. Pequeñas imágenes óseas hipodensas sin cambios.

IMPRESIÓN:
Nódulo pulmonar inferior izquierdo sin cambios. Linfonodo retrocrural derecho sin cambios.